TC de tórax

Hallazgos:
Vía aérea principal permeable. Derrame pleural mínimo a izquierda y moderado a derecha, con densidad de agua y sin signos de organización. No se observan engrosamientos ni realce pleural. No se observa imágenes de condensación ni nódulos pulmonares sospechosos. Signos de enfermedad pulmonar difusa caracterizada por la presencia de fino retículo subpleural asimétrico bilateral de predominio basal izquierdo asociado a algunas áreas de vidrio esmerilado, engrosamiento septal y bronquiectasias/bronquiolectasias por tracción. No se observa panalización. Múltiples micronódulos con distribución perilinfática bilaterales de predominio lóbulos superiores, algunos de ellos se encuentran calcificados. Leve enfisema pulmonar paraseptal. Corazón de tamaño normal. Leve derrame pericárdico, algo mayor que en examen previo. Calcificaciones coronarias. Grandes vasos mediastínicos de calibre y trayecto conservados. No se identifican linfonodos mediastínicos mayores a 10 mm. Adenopatía hiliar derecha de 13 mm y otra prevascular izquierda de 10 mm. Los linfonodos mediastínicos se encuentran parcialmente calcificados. No se observa lesiones óseas infiltrativas ni destructivas.

Impresión:
Derrame pleural moderado a derecha y laminar a izquierda, que ha aumentado respecto a estudio previo. Resto del estudio sin cambios significativos.